Tomografía computada de tórax
Descripción de hallazgos: Examen técnicamente adecuado. Aorta de trayecto y calibre normales. Tronco de la arteria pulmonar de calibre normal ( 24mm ). No se observan defectos de llene en el árbol arterial pulmonar compatibles con trombos. Cámaras cardiacas de tamaño conservado, con relación VD/VI < 1. Grandes vasos mediastínicos sin alteraciones. No se observan linfonodos mediastínicos aumentados de tamaño. Superficies pleurales y pericardio sin alteraciones. Árbol traqueo-bronquial principal permeable. Pulmones adecuadamente insuflados, sin imágenes de condensación. No se observa nódulos pulmonares sospechosos, mayores de 3 mm. Esqueleto torácico sin lesiones.
Impresión: Examen sin hallazgos de significado patológico.